DESCRIPCIÓN DE HALLAZGOS:
Dos pequeños focos de condensación periféricos en el segmento lateral del lóbulo medio. No se observa signos sugerentes de fibrosis pulmonar. El árbol traqueobronquial principal se observa permeable. Las estructuras vasculares mediastínicas no presentan alteraciones salvo algunas placas ateromatosas calcificadas en las paredes de la aorta. Cámaras cardiacas de tamaño normal. Discreto engrosamiento por derrame pericárdico.

IMPRESIÓN:
Pequeños focos pulmonares periféricos en el lóbulo medio. El diagnóstico diferencial de estas imágenes incluye focos neumónicos versus infarto y menos probablemente lesión neoplásica.